TOMOGRAFÍA COMPUTADA DE TÓRAX

HALLAZGOS:
Han disminuido significativamente de tamaño las lesiones pulmonares compatibles con metástasis. El nódulo que media 2,9 cm. en el segmento superior del lóbulo inferior izquierdo actualmente mide 1,5 cm. en el mismo diámetro en que fue medido en examen anterior. El nódulo del segmento posterior del lóbulo inferior izquierdo que media 2,3 cm. actualmente mide 1,1 cm. y el nódulo del segmento posterior del lóbulo inferior derecho que media 2,6 cm. actualmente mide 1,3 cm. No se han agregado nuevos nódulos. Grandes vasos de configuración y calibre conservado. No se observan linfonodos hiliares o mediastínicos aumentados de tamaño. Corazón de tamaño normal. Superficies pleurales normales.

IMPRESIÓN:
Disminución significativa de tamaño de los nódulos pulmonares al comparar con estudio previo.